Hallazgos: Vía aérea principal permeable. No se observa imágenes de condensación. Nódulo sólido de 4 mm (imagen 32) en segmento apicoposterior del LSI. Superficies pleurales y pericardio sin alteraciones. Corazón de tamaño normal. Placas cálcicas en vasos coronarios. Grandes vasos mediastínicos permeables, de calibre conservado. Arteria subclavia derecha aberrante, como variante anatómica. No se observa linfonodos mediastínicos ni axilares aumentados de tamaño. Algunas calcificaciones en relación a linfonodos hiliares derecho y subcarinal. Esqueleto torácico sin lesiones infiltrativas ni traumáticas evidentes. Nódulo tiroideo derecho hipodenso de 5 mm.
Impresión: Pequeño nódulo en LSI, inespecífico. Ateromatosis coronaria. Nódulo tiroideo derecho.